Tomografía computada de tórax

Descripción de hallazgos:
Árbol tráqueo-bronquial principal permeable. Presenta pequeño divertículo traqueal y secreción mucosa en tráquea distal. Grandes vasos mediastínicos de trayecto y calibre normal. Se mantiene aumento de calibre de la arteria bronquial derecha, que nace a la derecha del arco áortico. Enfisema pulmonar centrolobulillar y paraseptal bilateral con bulas apicales, sin cambios significativos. Linfonodos mediastínicos sin cambios significativos. La masa del lóbulo superior derecho no presenta cambios de significación, mide 30 mm. La segunda masa ubicada en el segmento anterior del lóbulo superior derecho, actualmente mide 4,2 x 3.1 cm, y ha aumentado de tamaño respecto al examen anterior especialmente evidente en el plano transversal. Los nódulos parcialmente calcificados ubicados en los segmentos del pulmón izquierdo, no presentan variación significativa: Segmento 8.09.2011 11.10.2011 27.12.2011 15.02.2012 Língula 10 21 22 20 Medial basal AM izquierdo 9 14 15 14 Medial basal izquierdo 9 12 12 13 Basal posterior izquierdo 4 11 10 8 Se observa en segmento basal posterior del LII aumento de tamaño de nódulo presente previamente, que aumenta de 7 mm a 19 mm, con calcificaciones centrales y periféricas en su interior.

Impresión:
Control neoplasia pulmonar. Aumento de tamaño de masa del LSD. Nódulos pulmonares en control estables, sin embargo hay un nódulo en el LII que ha aumentado significativamente de tamaño.